TOMOGRAFÍA COMPUTADA DE TÓRAX

DESCRIPCIÓN DE HALLAZGOS:
Árbol traqueobronquial principal permeable. Disminución del neumotórax derecho siendo actualmente laminar apical, de forma bilateral. Resolución casi completa del neumo mediastino. El enfisema pulmonar y los cambios fibróticos previamente descritos no han presentado variación. Se ha sumado extensa condensación en el lóbulo inferior derecho. No se observa derrame pleural. Corazón de tamaño normal. Pericardio fino. Tronco pulmonar mide 26 mm. Persiste adenopatía paratraqueal derecha de 12 mm. Catéter venoso epicutáneo izquierdo con extremo distal en la vena innominada. Sonda enteral avanzada a abdomen.

IMPRESIÓN:
Extenso compromiso pulmonar con fenómenos de organización y/o fibrosis (distorsión de la arquitectura pulmonar, bronquiectasias y bronquiolectasias por tracción, reticulo intralobulillar) . Aparición de foco de condensación en el lóbulo inferior derecho.